Tomografía computada de tórax

Hallazgos:
Árbol traqueo-bronquial principal permeable, con leve engrosamiento bronquial bilateral, mayor a derecha. Extenso vidrio esmerilado que compromete todo el lóbulo medio e inferior derecho y algunas áreas del segmento posterior del lóbulo superior derecho, de la lingula y del segmento basal posterior del lóbulo inferior izquierdo, que ha progresado respecto a estudio previo. Se asocia a leve engrosamiento septal liso. Leve derrame pleural izquierdo, de menor cuantía respecto a examen previo, con densidad de agua. Pequeñas opacidades nodulillares en las cisuras mayores. Corazón de tamaño normal. Mínima cantidad de liquido pericardico. Grandes vasos mediastínicos de trayecto y calibre normales. No se observan linfonodos mediastínicos aumentados de tamaño. Esqueleto torácico sin lesiones destructivas.

Impresión:
Extenso vidrio esmerilado mayor a derecha, de mayor extensión que en estudio previo, hallazgo inespecífico que se debe correlacionar con antecedentes clínicos. Engrosamiento de las paredes bronquiales. Derrame pleural izquierdo de menor cuantía.